Informe de TC de tórax

Hallazgos:
Estabilidad en la extensión del hematoma intramural aórtico con origen inmediatamente distal a la emergencia del tronco coronario izquierdo, y compromiso hacia la porción abdominal, sin cambios significativos. Diámetro máximo en la aorta ascendente de 46 mm. Origen de las arterias coronarias y vasos supraaórticos permeables, de calibre normal. En el espesor del hematoma intramural aórtico se observa una pequeña laguna de medio de contraste a nivel del arco aórtico distal. No se reconoce la pequeña laguna previamente descrita en la aorta descendente supradiafragmática. El tronco de la arteria pulmonar mide 28 mm, sin cambios. Arterias bronquiales de calibre conservado. Corazón de tamaño normal. Leve derrame pericárdico. Leve derrame pleural izquierdo y laminar a derecha, con densidad líquida. Vía aérea principal permeable. Enfisema paraseptal y centrolobulillar sin cambios. Foco de condensación y opacidades en vidrio esmerilado en el segmento posterior del LSD de mayor magnitud. Han aparecido focos de condensación en ambos segmentos basales posteriores de los lóbulos inferiores, con una atelectasia pasiva basal a izquierda y bandas atelectásicas basales derechas. En los segmentos posterior del LSD, apicoposterior del LSI y língular inferior se observa nódulos centrolobulillares y algunas densidades en vidrio esmerilado este cambios significativos. Adenopatía paratraqueal inferior e hiliar izquierda de 11 mm, sin cambios. Resto sin variaciones significativas.

Impresión diagnóstica:
Hematoma intramural de la aorta toracoabdominal Standford A, sin variaciones significativas. Focos de condensación bilaterales y signos de bronquiolitis difusa, de aspecto inflamatorio - Infeccioso. Derrame pericárdico laminar. Derrame pleural bilateral, laminar a derecha y leve a izquierda, de mayor cuantía respecto a examen previo.